TC DE TÓRAX

HALLAZGOS:
Se logra adecuado contraste a nivel de arteria pulmonar y ramas segmentarias. En la rama de la arteria pulmonar derecha para el segmento basal posterior se observa un defecto de llene sugerente de trombo. Arteria pulmonar a nivel de la bifurcación de calibre normal, con un diámetro de 27 mm. Cámaras cardiacas de tamaño normal, sin desviación de septo y con relación VD/VI menor a 1. Árbol tráqueo-bronquial principal permeable. Grandes vasos mediastínicos de trayecto y calibre normal. Pulmones bien insuflados, sin imágenes de condensación ni nódulos. Densidad en vidrio esmerilado en el segmento lingular superior. Atelectasias subsegmentarias en todos los segmentos de ambos lóbulo inferiores y en el lóbulo superior derecho. No se observa derrame pleural. Linfonodo paracardíaca de tamaño aumentado.Múltiples lesiones líticas esternales, vertebrales, costales, escapulares y humerales, con aspecto de implantes secuendarios.

IMPRESIÓN:
Signos de tromboembolismo pulmonar en lóbulo inferior derecho. Múltiples atelectasias subsegmentarias bilaterales. Lesiones óseas laicas múltiples, con aspecto de implantes secundarios.